Hallazgos: Árbol traqueo-bronquial principal permeable. Engrosamiento de las paredes bronquiales del lóbulo inferior izquierdo, asociado a áreas de atrapamiento aéreo y patrón en mosaico. no se observan lesiones en dos bronquiales. Nódulos sólidos de ambos lóbulos inferiores sin cambios (imagen 85 LID, imagen 11 LII). Opacidades lineales de aspecto cicatricial bibasales. Superficies pleurales y pericardio sin alteraciones. Grandes vasos mediastínicos de trayecto y calibre normales. Defecto de llene lineal en arteria segmentaria basal lateral del lóbulo inferior derecho. No se observan signos de sobrecarga derecha. Corazón de tamaño normal. No se observan linfonodos mediastínicos aumentados de tamaño. Lesiones escleróticas en cuerpos vertebrales de T8, T9 y T12, y costales bilaterales que no estaban presentes en estudio previo. Catéter de quimioterapia en hemitórax derecho con su extremo distal en vena cava superior.
Impresión diagnóstica: Hallazgos compatibles con tromboembolismo pulmonar segmentario sin signos de sobrecarga ventricular. Nódulos pulmonares bilaterales sin cambios significativos. Signos de atrapamiento aéreo en el lóbulo inferior izquierdo. Lesiones escleróticas en cuerpos vertebrales dorsales y costales, no visibles en estudio previo, compatibles implantes secundarios.